Informe de TC de tórax
Descripción de hallazgos: Árbol tráqueo-bronquial principal permeable. Grandes vasos mediastínicos de trayecto y calibre normal. Corazón de tamaño normal. Pulmones bien insuflados, sin imágenes de condensación. Se observa pequeña opacidad aplanada en segmento basal anteromedial izquierdo. No se observa derrame pleural. No se observa linfonodos mediastínicos ni hiliares aumentados de tamaño. Pequeño linfonodo de 5 mm paracardiaco anterior.
Impresión: Sin evidencia de diseminación torácica de primario conocido.